Informe de TC de tórax
Hallazgos: Se ha instalado un catéter de drenaje multipropósito pleural derecho con extremo distal en receso costofrénico posterior. Ha disminuido significativamente el derrame pleural derecho, actualmente con escasas burbujas aéreas. Persiste leve derrame pleural izquierdo, de menor cuantía. Reexpansión significativa de la atelectasia del lóbulo inferior derecho, persistiendo una segmentaria basal posterior derecha y subsegmentarias en lóbulo inferior izquierdo. Persiste atelectasia del lóbulo medio. Han aparecido pequeñas opacidades nodulares en vidrio esmerilado en el segmento superior del lóbulo inferior izquierdo. Las opacidades del lóbulo superior derecho sin variaciones significativas. Destaca la aparición de gas en la colección subfrénica derecha conocida, lo que puede sugerir la presencia de una fístula hacia la pleura, la que no es visible categóricamente en este estudio. Resto del estudio sin cambios significativos que consignar.